Tomografía computada de tórax
Hallazgos: Árbol tráqueo-bronquial principal permeable. Grandes vasos mediastínicos de trayecto y calibre normales. Pulmones sin imágenes de condensación ni nódulos mayores a 4 mm. Se observa gran nódulo tiroideo izquierdo heterogéneo, con pequeñas calcificaciones en su espesor y que mide 32 mm de diámetro mayor. Otro nódulo de similares características que impresiona depender del LID, se extiende hacia el mediastino anterior hasta la división del tronco arterial braquiocefalico. Este nódulo contacta la pared anterior de la arteria carótida común derecha. Linfonodos peritiroideos de hasta 7 mm. No se observa derrame pleural. No se observa linfonodos mediastínicos aumentados de tamaño. Corazón de tamaño normal. Esqueleto torácico sin lesiones. Imagen focal hepática hipodensa de 10 mm en el segmento VII y quiste de 9 mm en el segmento VIII. Sobredistensión de la vesícula biliar, asociado a pequeñas calcificaciones parietale y un posible cálculo de 5 mm. Dilatación de la vía biliar intra y extrahepática hasta 9 mm en el colédoco, afinándose hacia distal.
Impresión diagnóstica: Bocio nodular endotorácico. Sobredistension vesicular, con vesícula en porcelana y posible colelitiasis. Dilatación de la vía biliar intra y extrahepática.